Tomografía computada de tórax
Hallazgos: Árbol traqueo bronquial principal permeable. En la región central del lóbulo superior derecho se observa un nódulo de forma irregular, de 12 mm de diámetro, con broncograma aéreo, en este mismo lóbulo hay varias opacidades centrolobulillares en formas irregulares algunas ramificadas, también presentes en la región central del lóbulo inferior derecho. Línea parenquimatosa subpleural en lóbulo inferior izquierdo. Banda atelectásica en segmento apical del lóbulo superior derecho. Incremento del tejido adiposo mediastínico y subpleural con los caracteres de lipomatosis. Aorta y arteria pulmonar de calibre normal. Extensas calcificaciones de la aorta y las arterias coronarias. Corazón de tamaño normal, no observo engrosamiento ni calcificación del pericardio. No hay derrame pleural ni neumotórax. Como variante anatómica se ve un lóbulo de la vena ácigos.
Impresión: Nódulo irregular y opacidades centrolobulillares en lóbulo superior derecho e inferior derecho, que pueden ser de origen infeccioso. Lipomatosis mediastínica. Ateromatosis cálcica aorto coronaria.